Informe de TC de tórax

Descripción de hallazgos:
Árbol tráqueo-bronquial principal permeable. Grandes vasos mediastínicos de trayecto y calibre normal. Pulmones bien insuflados, sin imágenes de condensación ni nódulos. Las áreas de atenuación en vidrio esmerilado en segmentos posteriores del pulmón derecho, permanecen sin cambios significativos. No se observa derrame pleural. No se observa linfonodos mediastínicos aumentados de tamaño. Corazón de tamaño normal.

Impresión:
Control de Ca testicular sin evidencias de diseminación intratorácica de su enfermedad de base..